TC DE TÓRAX

HALLAZGOS:
Árbol traqueo-bronquial principal permeable. Leve dilatación bronquial en língula y lóbulos inferiores. Pulmones sin imágenes de condensación. Tenues opacidades centrolobulillares mal definidas en vidrio esmerilado periféricas en los lóbulos superiores. Pequeños nódulos pulmonares bilaterales, menores de 4 mm (imágenes 54, 97, 140, 178, 287). No se observa nódulos sospechosos. Algunos quistes pulmonares bilaterales con contenido aéreo, de hasta 18 mm y leve enfisema centrolobulillar y paraseptal. Superficies pleurales y pericardio sin alteraciones. Corazón de tamaño normal. Grandes vasos mediastínicos de trayecto y calibre normales. Placas de ateroma calcificadas y otras hipodensas en la aorta y troncos supraaórticos. No se observa linfonodos mediastínicos aumentados de tamaño. Esqueleto torácico sin lesiones destructivas ni infiltrativas evidentes.

IMPRESIÓN:
Signos de bronquiolitis respiratoria y leve enfisema pulmonar, hallazgos en contexto de hábito tabáquico. Pequeños nódulo pulmonares bilaterales, inespecíficos. Ateromatosis aórtica y de troncos supraaórticos.